Descripción de hallazgos:
Árbol tráqueo-bronquial principal permeable. Grandes vasos mediastínicos de trayecto y calibre normal. Opacidades parcheadas en vidrio esmerilado bilaterales asociada a nódulos con configuración en árbol en brote de predominio en lóbulos medio e inferior derecho Focos de relleno alveolar de localización subpleural en los segmentos del lobulo medio. No se observa derrame pleural. No se observa linfonodos mediastínicos aumentados de tamaño. Corazón de tamaño normal. Tiroides de tamaño conservado, que en el aspecto más caudal del lóbulo derecho presenta nódulo ovalado, sólido-quistico, heterogéneo, con calcificaciones, de 27 mm de diámetro mayor. Vesícula biliar moderadamente distendida, de pared fina, con al menos dos cálculos de 31 mm y 19 mm. Ascenso de parte del fórnix gástrico a la cavidad torácica.

Impresión:
Focos de condensación del lobulo medio asociados a signos de proceso infeccioso de la vía aérea distal de lobulo medio e inferior derecho. Nódulo sólido-quistico tiroideo derecho. Colelitiasis. Hernia hiatal por deslizamiento.